TC DE TÓRAX

DESCRIPCIÓN DE HALLAZGOS:
Tráquea y árbol bronquial principal derecho permeable. Tubo traqueal a 34 mm de la carina. Obliteración del bronquio para el lóbulo inferior izquierdo por contenido endobronquial hipodenso, con atelectasia completa del mismo lóbulo. Han disminuido los nódulos centrolobulillares en vidrio esmerilado bilaterales en los lóbulos evaluables, persistiendo tenue vidrio esmerilado de distribución peribroncovascular. Atelectasias parciales lingular y basales posteriores derechas. Leve engrosamiento septal bilateral, menor que en examen previo. Engrosamiento pleural apical bilateral, sin cambios. Ha aparecido leve derrame pleural bilateral. Superficie pericárdica sin alteraciones. Corazón de tamaño normal. Grandes vasos mediastínicos de trayecto normal. Ateromatosis aórtica, coronaria y de troncos supraaórticos. Estenosis de la arteria subclavia izquierda descrita en examen previo. No se observa adenopatías mediastínicas. Esqueleto torácico sin lesiones destructives ni infiltrativas. Nódulos tiroideos bilaterales con extensión intratorácica, sin cambios. Catéter venoso central con extremo distal en vena cava superior. Sonda enteral con extremo distal en cámara gástrica.

IMPRESIÓN DIAGNÓSTICA:
Disminución de los focos hemorrágicos pulmonares bilaterales. Atelectasia lobar inferior izquierda con signos de obstrucción bronquial, que puede ser por secreciones y/o contenido hemático. Leve derrame pleural bilateral. Ateromatosis aortocoronaria y de troncos supraaórticos, con estenosis de la arteria subclavia izquierda. Bocio multinodular.